TC de tórax
Hallazgos: Árbol traqueo-bronquial principal permeable. Campos pulmonares con múltiples nódulos centro lobulillares, algunos en configuración de “árbol en brote”, asociado a opacidades acinares de predominio en el lóbulo superior derecho y ambos segmentos superiores de los lóbulos inferiores y en menor medida en el lóbulo medio y en la língula. En estas mismas ubicaciones se identifican algunas bronquiectasias y lesiones cavitadas confluentes, las de mayor diámetro en el lóbulo superior derecho Superficies pleurales y pericardio sin alteraciones. Corazón de tamaño normal. Grandes vasos mediastínicos de trayecto normal. Dilatación del tronco de la arteria pulmonar, mide hasta 33mm. Se observan algunos linfonodos mediastínicos aumentados de tamaño, a nivel paratraqueal inferior derecho y el de mayor tamaño a nivel subaortico de 11mm. Esqueleto torácico sin lesiones traumáticas ni infiltrativas evidentes.
Impresión: Los hallazgos descritos son compatibles con TBC pulmonar. Dilatación del tronco de la arteria pulmonar que puede estar en contexto de hipertensión pulmonar.